Informe de TC de tórax

Hallazgos:
Adecuada opacificación de la arteria pulmonar y sus ramas. No se observa defectos de llene en el árbol arterial pulmonar compatibles con trombos. Tronco de la arteria pulmonar de calibre normal, mide 27 mm de diámetro. Corazón levemente aumentado de tamaño, con relación VD/VI < 1. Grandes vasos mediastínicos de calibre y trayecto conservados. Ateromatosis calcificada aórtica, de los vasos supra-aorticos y arterias coronarias. No se observan linfonodos mediastínicos aumentados de tamaño. No se observa derrame pleural. Pericardio sin alteraciones. Árbol traqueo-bronquial principal permeable. No se observa focos de condensación ni nódulos mayores 5 mm. Escasas bandas atelectásicas subsegmentarias bibasales. Esqueleto torácico sin lesiones traumáticas ni infiltrativas evidentes.

Impresión:
Examen sin evidencia de tromboembolismo pulmonar. Leve cardiomegalia. Ateromatosis calcificada aorto-coronaria.